Informe de TC de tórax

Hallazgos:
Árbol traqueo-bronquial principal permeable. Pulmones adecuadamente insuflados, sin imágenes de condensación ni nódulos mayores de 5 mm. Superficies pleurales y pericardio sin alteraciones. Corazón de tamaño normal. Grandes vasos mediastínicos de trayecto y calibre normales. No se observa linfonodos mediastínicos aumentados de tamaño. Se observa defecto de unión de la apófisis espinosa de T5 que pudiese corresponder a núcleo de osificación o fractura antigua. No se observa lesiones óseas destructivas.

Impresión:
Examen sin evidencias de diseminación del primario conocido.